Informe de TC de tórax
Descripción de hallazgos: Árbol tráqueo bronquial principal permeable. Imágenes de enfisema paraseptal asociado a densidades reticulares, vidrio esmerilado y escasas bronquiolectasias por tracción (estas últimas indicando fibrosis). Estas imagenes no presentan variaciones con respecto a exámenes previos. No se observan focos de condensación ni nódulos. Superficies pleurales y pericardio sin alteraciones. Corazón de tamaño normal. Grandes vasos mediastínicos de trayecto y calibre normales. No se observan linfonodos mediastínicos aumentados de tamaño. Esqueleto torácico sin lesiones traumáticas ni infiltrativas evidentes.
Impresión: Signos de enfermedad pulmonar intersticial, asociada a enfisema, sin cambios en comparación a examen previo.